Informe de TC de tórax

Hallazgos:
Árbol traqueo-bronquial principal permeable. No se identifica focos de condensación ni nódulos sospechosos. No se identifica derrame pleural ni pericárdico. Grandes vasos mediastínicos de trayecto y calibre normal. No se identifica adenopatías mediastínicas ni hiliares. Corazón de tamaño normal. No se observa lesiones óseas en el tórax. Ausencia de glándula tiroides, con aumento homogéneo de la densidad de las de partes blandas en la región cervical baja, que

Impresión:
Clip metálico paratraqueal derecho. Impresión: Control de cáncer papilar de tiroides sin evidencias de diseminación en el tórax.